Tomografía computada de tórax
Hallazgos: Árbol tráqueo-bronquial principal permeable. Grandes vasos mediastínicos de trayecto y calibre normal. Calcificaciones parietales aorticas. Pulmones bien insuflados. Se observan dos nódulos en el segmento superior del LID de 2.5 mm y 3mm, respectivamente. No se observa derrame pleural. No se observa linfonodos mediastínicos aumentados de tamaño. Corazón de tamaño normal.
Impresión: Pequeños nódulos pulmonares de aspecto indeterminado.Si se decide controlarlos, se sugiere realizarlo en un plazo no menor a un año.